Informe de TC de tórax
Descripción de hallazgos: Tubo traqueal bien posicionado. Tráquea y bronquios principales permeables, con leve cantidad de contenido mucoso en tráquea y bronquio fuente izquierdo. Las escasas opacidades en vidrio esmerilado en lóbulos superiores no han variado significativamente. No se han agregado focos categóricos de condensación. Persisten las atelectasias subsegmentarias de predominio basal bilateral. Aorta levemente dilatada en segmento torácico ascendente y placas ateromatosas parcialmente calcificadas, sin variación. Pericardio sin derrame significativo. Derrame pleural bilateral de escasa cuantía, que ha aumentado levemente. Corazón aumentado, tamaño. No se identifican adenopatías hiliares ni mediastínicas. Sonda que transcurre por esófago torácico con extremo distal infradiafragmático. Líneas venosas derechas, con extremos distales en vena cava superior.
Impresión diagnóstica: Tenues focos de opacidad en vidrio esmerilado bilaterales, sin cambios. Mínimo derrame pleural, con atelectasias subsegmentaria bibasales. Leve dilatación de la aorta torácica ascendente y ateromatosis. Bocio.